INFORME DE TC DE TÓRAX
DESCRIPCIÓN DE HALLAZGOS: Moderado enfisema centrolobulillar y paraseptal de predominio en los lóbulos superiores, con una bula de 3.5 cm en el lóbulo superior izquierdo. No se observa imágenes de condensación ni nódulos. Arbol tráqueo bronquial principal permeable. Grandes vasos mediastínicos de trayecto y calibre normal. Ateromatosis cálcica aórtica. No se observa derrame pleural ni neumotórax. No se observa linfonodos mediastínicos aumentados de tamaño. Corazón de tamaño normal. No se observa derrame pericárdico.
IMPRESIÓN DIAGNÓSTICA: Moderado enfisema centrolobulillar y paraseptal. Ateromatosis aórtica.